Tomografía computada de tórax

Hallazgos:
Cambios postquirúrgicos en relación a resecciones de nódulo subpleural del LSD, de nódulo calcificado izquierdo de la língula y de nódulo paracisural izquierdo. En el presente estudio el nódulo del segmento anterior del LSD ha aumentado de tamaño, antes medía 9 mm y ahora 17 mm (imagen 135/314), y el nódulo del segmento superior del LID se mantiene estable, mide 6 mm (imagen 173). En el pulmón izquierdo se observan bandas de aspecto cicatricial en el ápice en relación al material de sutura y bandas atelectásicas en língula y segmentos basales del LID. Adyacente al material de sutura apical izquierdo se delimita un nódulo calcificado de 18 mm. Árbol traqueo-bronquial principal permeable. Leve engrosamiento difuso de las paredes bronquiales. Pulmones sin imágenes de condensación. No se observa derrame pleural ni pericárdico. No se identifica neumotórax. Neumomediastino. Enfisema de las partes blandas de la pared torácica, mayor a izquierda y de la base del cuello. Corazón de tamaño normal. Grandes vasos mediastínicos de trayecto y calibre normales. No se observa adenopatías mediastínicas. Reservorio de quimioterapia en la región pectoral derecha con extremo distal en vena cava superior. Gran hernia diafragmática conocida, sin variaciones. Esqueleto torácico sin lesiones infiltrativas. Fracturas costales antiguas consolidadas.

Impresión:
Control de nódulos pulmonares, con aumento significativo del tamaño del nódulo del segmento anterior del LSD y estabilidad del nódulo del segmento superior del LID. Nódulo calcificado en relación a las suturas apicales izquierdas. Neumomediastino y enfisema de partes blandas de la pared torácica y base de cuello. Gran hernia diafragmática.